Tomografía computada de tórax
Hallazgos: Árbol tráqueo-bronquial principal permeable. Pequeñas opacidades lineales en lóbulo inferior derecho, de aspecto cicatricial, sin cambios respecto a estudio previo. No se identifican imágenes de condensación ni nódulos mayores a 4 mm. Superficies pleurales y pericardio sin alteraciones. Corazón de tamaño normal. Grandes vasos mediastínicos de trayecto y calibre normal. Tejido tímico en mediastino anterior. No se observa linfonodos mediastínicos aumentados de tamaño. No se observa lesiones óseas traumáticas ni destructivas.
Impresión diagnóstica: Estudio sin evidencias de diseminación intratorácica de patología de base.